TC DE TÓRAX
HALLAZGOS: Vía aérea principal permeable. Irregularidad algo nodular del lumen del tercio medio e inferior de la tráquea y bronquio fuente derecho, indeterminada. Masa sólida heterogénea polilobulada captante de contraste de aspecto neoplasico, centrada en los segmentos apical y posterior del lóbulo superior derecho, con áreas de necrosis. Hacia posterior impresiona invadir la pleura y grasa extrapleural, a medial contacta el cuerpo vertebral de T3 sin destrucción de la cortical, ha caudal invade la cisura oblicua con extensión al segmento superior del lóbulo inferior, a cefálico se asocia a un área de vidrio esmerilado con espículas que se extiende a la pleura. Hacia anterior invade bronquios subsegmentarios apicales y posteriores y posiblemente también las porciones distales de los bronquios segmentarios de esos segmentos. No identifico focos de condensación ni nódulos pulmonares a izquierda. Tampoco se observa derrame pleural ni neumotórax. Corazón de tamaño normal, sin derrame pericárdico. Ateromatosis parcialmente calcificada de la aorta principalmente en el arco y aorta descendente. aneurisma de 44 mm de diámetro de la aorta descendente en su segmento distal, parcialmente trombosado en la periferia. No se observan adenopatías mediastínicas. Linfonodo hiliar derecha de 7 mm. Lesión mixta expansiva en la décima costilla derecha con adelgazamiento de la cortical. Espondilosis dorsal, sin lesiones óseas destructivas. Clips metálicos en lecho vesicular.
IMPRESIÓN DIAGNÓSTICA: Masa pulmonar de lóbulo superior derecho de aspecto neoplásico, con extensión al lóbulo inferior, invasión pleural y compromiso de bronquios segmentarios y subsegmentarios apical y posterior ipsilaterales. Adenopatía hiliar derecha. Lesión mixta en la décima costilla, que podría ser de origen secundario.